TC de tórax

Hallazgos:
Examen técnicamente adecuado, con buena opacificación de la arteria pulmonar y sus ramas principales. No se observan defectos de llene en el árbol arterial pulmonar compatibles con trombos. Tronco de la arteria pulmonar aumentado de calibre, mide 38 mm, sin cambios. Corazón aumentado de tamaño, con relación VD/VI < 1. Persiste la leve dilatación fusiforme del arco aórtico de hasta 41 mm. Restantes vasos mediastínicos de trayecto y calibre normales. Numerosas placas ateromatosas parcialmente calcificadas en aorta y vasos supraórticos. No se observan linfonodos mediastínicos aumentados de tamaño. Leve derrame pleural izquierdo. Pericardio sin alteraciones. Árbol traqueo-bronquial principal permeable. Pulmones sin imágenes de condensación ni nódulos mayores de 5mm. Bandas atelectásicas bibasales Esqueleto torácico sin lesiones traumáticas ni infiltrativas evidentes.

Impresión diagnóstica:
Examen sin evidencias de tromboembolismo pulmonar. Signos de hipertensión pulmonar. Leve derrame pleural izquierdo. Resto del estudio sin cambios significativos.